TC de tórax

Descripción de hallazgos:
Vía aérea principal permeable. Escasas secreciones traqueales. Leve engrosamiento difuso de la paredes bronquiales e impactaciones mucosas subsegmentarias. Pequeño nódulos subsólidos centrolobulillares en ambos lóbulos superiores. No se observan nódulos sospechosos ni focos de condensación. Leve enfisema paraseptal. Bandas atelectásicas bibasales. Superficies pleurales sin alteraciones. Corazón de tamaño normal. Pericardio fino. Grandes vasos mediastínicos de trayecto calibre normal. Placas de ateroma cálcicas en arco aórtico. No se observa adenopatías axilares ni mediastínicas. Múltiples lesiones óseas predominantemente blásticas y en menor medida líticas, que comprometen ampliamente los cuerpos vertebrales, esternón, arcos costales bilaterales, escápulas y cabeza humeral derecha. Secuelas de fractura costales del séptimo y octavo arcos costales anteriores izquierdos. Colecistolitiasis, sin cambios.

Impresión:
Extenso compromiso metastásico de predominio blástico del esqueleto óseo torácico. Leve enfisema pulmonar y signos de bronquiolitis respiratoria asociados al hábito tabáquico. Ateromatosis aórtica.